Tomografía computada de tórax
Descripción de hallazgos: Examen técnicamente adecuado, con buena opacificación de la arteria pulmonar y sus ramas. No se observan defectos de llene en el árbol arterial pulmonar compatibles con trombos. Tronco de la arteria pulmonar de 25 mm de diámetro. Cámaras cardiacas de tamaño conservado, con relación VD/VI < 1. Ateromatosis aórtica y supra aórticas. No se observan linfonodos mediastínicos aumentados de tamaño. Superficies pleurales y pericardio sin alteraciones. Árbol traqueo-bronquial principal permeable. Tenues opacidades en vidrio esmerilado bilateral de distribución predominantemente periférica que comprometen todos los lóbulos pulmonares, algunas de morfología redondeada. Además se identifican algunas bandas pleuroparenquimatosas en ambas bases. Esqueleto torácico sin lesiones.
Impresión: Examen sin evidencias de tromboembolismo pulmonar. Opacidades en vidrio esmerilado bilaterales con patrón típico para COVID-19. Ateromatosis aórtica y supraaórtica.